TOMOGRAFÍA COMPUTADA DE TÓRAX
HALLAZGOS: Árbol tráqueo-bronquial principal permeable. Pulmones de volumen y arquitectura normales, contactanto con la cisura menor se observa un nódulo sólido de 8 mm de diámetro, de aspecto indeterminado. Grandes vasos mediastínicos de trayecto y calibre normal. Pulmones bien insuflados, sin imágenes de condensación. No se observa derrame pleural. No se observa linfonodos mediastínicos aumentados de tamaño. Corazón de tamaño normal.
IMPRESIÓN: Nódulo pulmonar de aspecto indeterminado, se sugiere control en 3 o 6 meses.